Informe de TC de tórax
Hallazgos: Árbol traqueo-bronquial principal permeable. Pulmones sin imágenes de condensación ni nódulos sospechosos. Leve enfisema centrolobulillar y paraseptal. Leve - moderado derrame pleural bilateral. Corazón de tamaño normal. Derrame pericárdico. Se observa conglomerado de adenopatías mediastínicas con centro hipodenso, principalmente en región cervical baja, y mediastino superior, en regiones prevascular, paratraqueal, subcarinal e hiliar de variado tamaño, que en conjunto mide aproximadamente 9 x 14 cm en sus ejes transverso y céfalo-caudal. Esta rodea los principales vasos y estructuras mediastínicas, determinando compresión del tercio medio y superior de la vena cava superior y de la vena yugular izquierda, y trombosis de la vena yugular derecha. Dilatación aneurismática del tercio inferior de la aorta descendente de hasta 32 mm. Resto de los grandes vasos mediastínicos de trayecto y calibre normales. Bocio. Esqueleto torácico sin lesiones traumáticas evidentes.
Impresión diagnóstica: Conglomerado de adenopatías mediastínicas y cervicales bajas, sugerente de proceso linfoproliferativo, probablemente linfoma, que determina compresión del tercio medio y superior de la vena cava superior y de la vena yugular izquierda, y trombosis de la vena yugular derecha. Leve enfisema centrolobulillar y paraseptal. Leve - moderado derrame pleural bilateral. Derrame pericárdico. Dilatación aneurismática de la aorta descendente. Bocio.